TC de tórax
Hallazgos: Árbol traqueo-bronquial principal permeable. No se observa focos de condensación. El nódulo de 4 mm peribronquiolar en el segmento basal lateral del lóbulo inferior derecho (imagen de 214) no ha presentado variaciones. No han aparecido nuevos nódulos. Superficies pleurales y pericárdica sin alteraciones. Corazón de tamaño normal. Grandes vasos mediastínicos de calibre y trayecto normales. Esqueleto torácico sin lesiones traumáticas ni infiltrativas evidentes. Reservorio de quimioterapia de la región pectoral derecha y catéter con extremo distal en vena cava superior, sin cambios de posición.
Impresión: Pequeño nódulo pulmonar derecho, sin variaciones.